Informe de TC de tórax
Descripción de hallazgos: Se logra adecuado contraste a nivel de arteria pulmonar y ramas segmentarias. No se observan defectos de llene sugerentes de trombos. Arteria pulmonar a nivel de la bifurcación de calibre normal, mide 29 mm. Cámaras cardiacas de tamaño normal, sin desviación de septo y con relación VD/VI menor a 1. Árbol tráqueo-bronquial principal permeable. Grandes vasos mediastínicos de trayecto y calibre normal. Aorta toracica de calibre conservado, con placas de ateroma calcificadas parietales. Pulmones bien insuflados, sin imágenes de condensación. Bandas de aspecto cicatriciales en segmento apical y apicoposterior de ambos lobulos superiors. No se observa derrame pleural. No se observa linfonodos mediastínicos aumentados de tamaño. Aumento de calibre de arterias bronquiales, miden hasta 4 mm de diametro. Neumoperitoneo en cortes abdominales altos, de escasa cuantia.
Impresión diagnóstica: Examen negativo para tromboembolismo pulmonar. Bandas cicatriciales apicales. Tenue prominencia y tortuosidad de arterias bronquiales, inespecifico. Ateromatosis aortica.